INFORME DE TC DE TÓRAX

HALLAZGOS:
Artefacto de movimiento y respiración del paciente Árbol tráqueo-bronquial principal permeable. Engrosamiento bronquial de predominio basal. Opacidades en vidrio esmerilado mal definidas bilaterales de predominio basal. No se observan imágenes de condensación ni nódulos. Atelectasias subsegmentarias en el lóbulo medio y língula. Imagen quística subpleural de 15 mm en el segmento basal anteromedial del lóbulo inferior izquierdo. Superficies pleurales y pericardio sin alteraciones. No se observa derrame pleural. Corazón de tamaño aumentado de predominio de cavidades izquierdas. No se identifican derrame pericárdico. Sonda marcapasos bicameral Grandes vasos mediastínicos de trayecto y calibre normal. Ateromatosis mixta del arco aórtico y de la arteria subclavia izquierda, la que determina una estenosis menor a 50%. No se observa linfonodos mediastínicos aumentados de tamaño. Hemangiomas entre los cuerpos vertebrales de D6 y D11.

IMPRESIÓN:
Hallazgos atípicos para neumonía COVID-19. Quiste pulmonar izquierdo. Aumento de tamaño de cavidades cardiacas. Ateromatosis coronaria Ateromatosis mixta aórtica y de la arteria subclavia izquierda.